TC de tórax

Hallazgos:
Árbol tráqueo bronquial principal permeable. Tráqueocele postero-lateral derecho de aproximadamente 33 x 33 x 16 mm. No observo focos de condensación ni nódulos pulmonares. No observo derrame pleural. Corazón de tamaño normal. Pericardio sin alteraciones. Grandes vasos mediastínicos de calibre y trayecto conservados. No observo linfonodos mediastínicos aumentados de tamaño. Hernia hiatal gastroesofágica por deslizamiento. Esqueleto torácico sin lesiones óseas infiltrativas ni traumáticas evidentes.

Impresión diagnóstica:
Hernia hiatal por deslizamiento. Traqueocele sin signos de complicación.